Informe de TC de tórax
Hallazgos: Examen técnicamente adecuado, con buena opacificación de la arteria pulmonar y sus ramas. No se observan defectos de llene categóricos en el árbol arterial pulmonar compatibles con trombos. Tronco de la arteria pulmonar de 30 mm de diámetro. Cámaras cardiacas de tamaño conservado, con relación VD/VI < 1. Ateromatosis aortocoronaria y vasos supraaórticos. Pequeño linfonodo de 8 mm hiliar izquierdo y algunos cervicales inferiores menores de 10 mm Derrame pleural bilateral, mayor a derecha. Pericardio sin alteraciones evidentes. Tráquea y bronquios principales permeables. Tubo traqueal ubicado 46 mm de la carina. Atelectasia de los segmentos basales de lóbulo inferior izquierdo. Foco de condensación con epicentro en el segmento posterior del lóbulo superior derecho, asociado a focos de vidrio esmerilado, en los segmentos anterior y apical del lóbulo superior derecho y segmento lingulares. No se observan signos de necrosis o excavación. Sonda enteral con extremo distal en estómago. Catéteres yugulares bilaterales con extremos distales en vena cava superior Esqueleto torácico sin lesiones traumáticas ni infiltrativas.
Impresión: Examen sin evidencia de tromboembolismo pulmonar. Foco de condensación del lóbulo superior derecho asociado a áreas de vidrio esmerilado, de posible origen infeccioso, como primera posibilidad. Atelectasia basal izquierda. Derrame pleural bilateral leve, mayor a derecha. Arteria pulmonar aumentada de calibre. Ateromatosis aortocoronaria y de vasos supraaórticos.